Informe de TC de tórax

Descripción de hallazgos:
Tráquea y bronquios principales permeables y de calibre normal. Dilatación del tronco de la arteria pulmonar (35 mm). Densidades reticulares y zonas de atenuación en vidrio esmerilado con patrón en mosaico. Escasas zonas de atrapamiento aéreo. No se observa derrame pleural, condensación ni neumotórax. Linfonodos prevasculares y paratraqueal inferior derecho discretamente aumentado de tamaño, Corazón de tamaño normal. Sin derrame pericárdico. Aorta de trayecto y calibre normal. Pequeña placa calcificada en raíz aórtica. Cambios degenerativos de columna vertebral. Costillas cervicales bilaterales. Esqueleto torácico sin alteraciones.

Impresión:
Enfermedad intersticial sin elementos de fibrosis, asociada a patología de la vía aérea y signos de hipertensión pulmonar. Considerar la posibilidad de enfermedad del tejido conectivo. En el diagnóstico diferencial puede considerarse una Neumonia por hipersensibilidad.